Descripción de hallazgos: Artefacto de movimiento, lo que degrada la calidad de la imagen. Adecuado contraste de arteria pulmonar y ramas principales. No se observa defectos de llene sugerentes de trombos. Tronco de la arteria pulmonar de calibre normal, mide 27 mm. Cámaras cardíacas de tamaño conservado, con una relación ventrículo derecho-ventrículo izquierdo menor a 1. Aorta de calibre normal, con algunas placas de ateroma parietales y en troncos supraaórticos. No se observa linfonodos mediastínicos mayores de 10 mm. Vía aérea principal permeable, con algunas imágenes de impactación mucosa en bronquios segmentarios y subsegmentarios. Tubo de traqueostomía bien situado. Densidades lineales en el lóbulo superior derecho, de aspecto residual. Opacidades en vidrio esmerilado, perihiliares bilaterales y en lóbulos inferiores, menor que en estudio previo. Leve derrame pleural bilateral y condensación atelectásica asociada al derrame. Sonda enteral con extremo avanzado al abdomen. Vía venosa yugular izquierda con extremo venoso braquio cefálico izquierdo. Colapso del cuerpo vertebral T4 asociado a masa de partes blandas, con retropulsión que comprime el saco dural.
Impresión: Examen sin evidencias de tromboembolismo pulmonar. Opacidades en vidrio esmerilado bilaterales de menor magnitud que en estudio anterior. Leve derrame pleural bilateral. Ateromatosis cálcica aórtica y de troncos supraaórticos. Colapso de vértebra dorsal T4, compatible con implante secundario.